Hallazgos: Vía aérea principal permeable. No se observa focos de condensación. Nódulos subpleurales, ovalados y poligonales derechos, con aspecto de linfonodos intrapulmonares. No se observa otros nódulos. No se identifica derrame pleural. Dilatación de la arteria pulmonar, mide 32 mm. Calcificaciones parietales aórticas y en troncos supraaórticos. Corazón de tamaño conservado. Calcificaciones en arterias coronarias y en el plano valvular aórtico. No se observa derrame pericárdico. Cambios quirúrgicos en relación a la vena cava inferior. No se identifica adenopatías según criterio de tamaño. Sin lesiones óseas de carácter agresivo. Catéter central periférico izquierdo, con extremo distal en vena cava superior. Hígado trasplantado con múltiples lesiones hipodensas, descrito en tomografía reciente. Nódulo sólido subdiafragmático posterior derecho de aproximadamente 23 mm.
Impresión diagnóstica: Ateromatosis aortocoronaria. Dilatación de la arteria pulmonar.